Hallazgos: Árbol traqueo-bronquial principal permeable. No se observan imágenes de condensación. Pequeño nódulo sólido pulmonar en segmento basal lateral del lóbulo inferior izquierdo de 5 mm. Tenues opacidades reticulares en el aspecto posterior y medial del lóbulo inferior derecho, inespecífico. Superficies pleurales y pericardio sin alteraciones. Pequeño defecto diafragmático posteromedial derecho con contenido adiposo, sin signos de complicación. Grandes vasos mediastínicos de calibre y trayecto conservado. Corazón de tamaño normal. No se identifican adenopatías mediastínicas ni hiliares. Esqueleto torácico sin lesiones agresivas.
Impresión: Pequeño nódulo pulmonar basal izquierdo, inespecífico.